Hallazgos: Tráquea y bronquios principales permeables. Opacidades en vidrio esmerilado periféricas en todos los lóbulos, focos de condensación y bandas parenquimatosas bilaterales de predominio posterior y en lóbulos inferiores. Superficies pleurales y pericardio sin alteraciones. Corazón de tamaño normal. Grandes vasos mediastínicos de trayecto y calibre normal. Tronco de la arteria pulmonar de 29 mm. Calcificaciones parietales en arco y aorta descendente. Como variante la arteria vertebral izquierda nace desde el arco aórtico. Adenopatías hiliar derecha y subcarinales de hasta 13mm Esqueleto torácico sin lesiones infiltrativas ni traumáticas evidentes. Cambios degenerativos en columna torácica.
Impresión: Hallazgos descritos altamente sospechosos de Neumonía Covid 19. Ateromatosis aórtica. Adenopatías mediastínicas, posiblemente reactivas.